Informe de TC de tórax
Hallazgos: Árbol tráqueo-bronquial principal permeable. Neumotórax leve derecho (impresiona menor al 10%). No se observa neumotórax a izquierda. No se observan imágenes de condensación. Imágenes cistoideas menores de 2 mm en la periferia ambos vértices pulmonares. Material de sutura y cambios postiquirúrgicos en los ápices pulmonares. Dos nódulos pulmonares de 4 y 2 mm, sin cambios desde 2011, presuntamente benignos. No se observa derrame pleural. Grandes vasos mediastínicos de trayecto y calibre normales. No se observa linfonodos mediastínicos aumentados de tamaño. Corazón de tamaño normal.
Impresión diagnóstica: Neumotórax derecho leve. Pequeñas imágenes cistoideas en la periferia de los ápices pulmonares.